Informe de TC de tórax

Antecedentes clínicos:
Neoplasia de colon. Nódulos pulmonares. Control. Tromboembolismo pulmonar en tratamiento.

Hallazgos:
En el lóbulo superior se observa a atelectasia cicatricial con dilatación bronquial sin variaciones. En el segmento superior del lóbulo inferior persiste un foco de ocupación del espacio aéreo con bronquiectasias, retracción, nódulos satélite e impactación mucosa de la vía aérea que sugiere una lesión de origen granulomatoso. En el resto del parénquima no han aparecido focos de condensación ni nódulos. Superficies pleurales normales. Corazón y grandes vasos sin cambios. No se observan signos tromboembolismo pulmonar en este control. Aterosclerosis aórtica. Linfonodos mediastínicos e hiliares de tamaño normal. Pequeño nódulo tiroideo izquierdo. Estructura ósea sin lesiones.

Impresión:
Atelectasia cicatricial del lóbulo superior derecho sin variaciones. Foco de ocupación del espacio aéreo, bronquiectasias, impáctación mucosa y micronódulos en el segmento superior del lóbulo inferior derecho con aspecto de una lesión granulomatosa, sin variaciones singificativas.